Tomografía computada de tórax
Descripción de hallazgos: Vía aérea principal permeable. Leve engrosamiento parietal difuso de los bronquios. No se observa focos de condensación ni nódulos de carácter sospechoso. Algunas opacidades centrolobulillares sólidas en vidrio esmerilado confluentes en el pulmón derecho, peribroncovasculares. Pequeño quiste pulmonar aislado en el segmento superior del lóbulo inferior derecho. Leve derrame pleural bilateral. Grandes vasos mediastínicos de calibre conservado. Corazón de tamaño normal. Extensas calcificaciones en arterias coronarias. No se observa derrame pericárdico. Linfonodos mediastínicos paraaórticos y paratraqueales superiores e inferiores levemente aumentados de tamaño hasta 13 mm. Imágenes osteolíticas difusas en el esqueleto torácico, que no se observa fractura de aspecto reciente. Contenido cálcico en el lumen vesicular.
Impresión: Densidades centrolobulillares pulmonares derechas, posiblemente de origen inflamatorio. Leve derrame pleural bilateral. Pequeñas adenopatías mediastínicas. Compromiso osteolítico difuso, concordante con el diagnóstico de mieloma. Ateromatosis coronaria.